TC DE TÓRAX
DESCRIPCIÓN DE HALLAZGOS: Árbol tráqueo-bronquial principal permeable. Grandes vasos mediastínicos de trayecto y calibre normal. Pulmones bien insuflados, sin sombras de condensación. Se observan 3 pequeños nódulos con densidad en vidrio esmerilado, de 3 mm en el segmento apicoposterior del lóbulo superior izquierdo, de 5 mm en el segmento anterior del lóbulo superior izquierdo y de 6 mm en la língula, de aspecto indeterminado. Además hay 3 pequeños nódulos calcificados bilaterales, el mayor de ellos de 4 mm en el segmento anterior del lóbulo superior derecho, de aspecto benigno. Superficies pleurales y pericardio sin alteraciones. Linfonodos mediastínicos de tamaño normal. Corazón de tamaño normal. Esqueleto torácico sin lesiones.
IMPRESIÓN DIAGNÓSTICA: Nódulos pulmonares izquierdos de naturaleza indeterminada que se sugiere controlar con TC en 6 meses.